Tomografía computada de tórax

Descripción de hallazgos:
Árbol traqueo-bronquial principal permeable. Engrosamiento bronquial bilateral mayor en las bases Bronquiectasias y opacidades lineales irregulares basales bilaterales y en la língula. Atelectasia en ambos lóbulos inferiores, mayor izquierda, con focos de ocupación del espacio aéreo en lóbulos inferiores y en la língula. Impactación mucosa de la vía aérea distal. Opacidad mal definida en vidrio esmerilado de 11 mm en el segmento apical del LSD y en el segmento apicoposterior del lóbulo superior izquierdo. Nódulo de 6 mm en el segmento apical del LSD. Enfisema centrolobulillar y paraseptal. Superficies pleurales y pericardio sin alteraciones. Corazón de tamaño normal. Grandes vasos mediastínicos de trayecto y calibre normales. Ateromatosis aórtica. No se observan linfonodos mediastínicos aumentados de tamaño. Esqueleto torácico sin lesiones traumáticas ni infiltrativas evidentes. En imágenes de abdomen superior se observa hígado de contornos nodulares, con prominencia del caudado y lóbulo hepático izquierdo.

Impresión:
Signos de enfermedad de la vía aérea con atelectasia y bronquiectasias bibasales. Algunos signos inflamatorios periféricos y peribronquiales bilaterales. Moderado enfisema pulmonar. Ateromatosis aórtica. Signos de daño hepático crónico.